Informe de TC de tórax

Hallazgos:
Árbol tráqueo-bronquial principal permeable. No se identifica focos de condensación. Nódulo pulmonar de 5 mm en el segmento anterior del lóbulo superior izquierdo (imagen 156) y pequeño nódulo de 3 mm en el segmento basal lateral del lóbulo inferior izquierdo (imagen 234); otros nódulos de 3 mm calcificados en ambos campos pulmonares. Engrosamientos pleurales hiperdensos en el lóbulo superior derecho. No se identifica derrame pleural ni neumotórax. Superficie pericárdica sin alteraciones. Corazón de tamaño normal. Grandes vasos mediastínicos de calibre y trayecto habituales. Ateromatosis cálcica parietal aórtica. No se identifica linfonodos mayores de 10 mm, algunos pequeños linfonodos hiliares derechos calcificados. Imagen lineal hiperdensa de aspecto cicatricial en la región anterior del lóbulo superior derecho. Esqueleto torácico sin lesiones traumáticas ni infiltrativas. Riñón derecho, parcialmente visualizado, disminuido de tamaño con nefrolitiasis de 3 mm no obstructiva. Quistes parapiélicos renales bilaterales.

Impresión:
Engrosamiento pleural denso en el lóbulo superior derecho, probablemente secuelar. Ateromatosis aórtica. Nefropatía y nefrolitiasis no obstructiva a derecha.